TC de tórax
Hallazgos: Aorta torácica permeable, sin imágenes espontáneamente hiperdensas ni flap de disección, con escasas placas de ateroma parcialmente calcificadas en aorta ascendente. No se observa rotura, sin embargo la pared anterior es levemente irregular. Dilatación de aorta ascendente hasta 64 mm. en la porción tubular. La dilatación compromete también la raiz aórtica. Nacimiento alto de la coronaria derecha. Origen de los troncos supraaórticos, tronco celiaco, arteria mesentérica superior y arterias renales permeables. Tronco de la arteria pulmonar de calibre normal. Aumento de diámetro del ventrículo izquierdo, con leve aumento de grosor de sus paredes. Mínima cantidad de líquido pericárdico. Tubo de drenaje pericárdico con extremo adyacente al ventrículo derecho. No se observan linfonodos mediastínicos aumentados de tamaño. Aumento difuso de tamaño de la glándula tiroides. Vía aérea principal permeable. Condenación y atelectasia parcial de los lóbulos inferiores. Leve derrame pleural bilateral. Contenido espontáneamente hiperdenso en vesícula biliar
Impresión diagnóstica: Aneurisma de la aorta ascendente con compromiso de la raiz. Hipertrofia y dilatación del ventrículo izquierdo. Condensación y atelectasia parcial de los lóbulos inferiores. Leve derrame pleural bilateral. Bocio.